Hallazgos: Tráquea y bronquios principales permeables. Los dos nódulos pulmonares de mayor tamaño ubicados en el segmento superior del lobulo inferior izquierdo, de 9 y 10 mm de diámetro, han disminuido de tamaño y se han transformado en lesiones irregulares de contornos mal definidos, de aproximadamente 6 mm de diámetro. Ha aparecido una opacidad nodular de base pleural en el segmento basal medial del lóbulo inferior derecho de 1,5 cm de diamentro. Opacidad triangular de base pleural en el lóbulo superior derecho, de 8 mm de diámetro, sin variaciones. Septos interlobulillares engrosados en las bases pulmonares, sin variaciones. Linfonodos mediastinicos paratraqueales de 8 a 9 mm de diámetro en el eje menor, sin cambios. Ambos troncos venosos braquiocefálicos trombosados. El catéter de quimioterapia tiene su extremo distal en el tronco venoso braquiocefálico izquierdo. Abundante circulación colateral a través de la cual llega el medio de contraste al sistema venoso acigos. Corazón de tamaño normal. Discreto engrosamiento del pericardio.
Impresión: Control de Ca gástrico. Disminución de tamaño de los dos nodulos pulmonares de mayor tamaño en control previo. Aparición de nueva lesión pulmonar en el lóbulo inferior derecho. Trombosis de los troncos venosos braquiocefálicos.